Informe de TC de tórax

Hallazgos:
Árbol traqueo-bronquial principal permeable. Pulmones sin imágenes de condensación. Han regresado casi completamente el nódulo que se observaba en estudio anterior. En esta zona actualmente solo se observa un tenue aumento atenuación en vidrio esmerilado no mayor de 6 mm, lo que es compatible con un foco inflamatorio en regresión. No se observan nódulos sólidos mayores de 3 mm. Granuloma calcificado en el lóbulo inferior izquierdo. Superficies pleurales y pericardio sin alteraciones. Corazón de tamaño normal. Grandes vasos mediastínicos de trayecto y calibre normales. No se observan linfonodos mediastínicos aumentados de tamaño. Esqueleto torácico sin lesiones traumáticas ni infiltrativas evidentes.

Impresión:
Regresión casi completa del nódulo pulmonar basal derecho.